TC de tórax

Descripción de hallazgos:
Árbol traqueo-bronquial principal permeable. Pulmones sin imágenes de condensación ni nódulos sospechosos. Atelectasias lineales basales izquierdas. Superficies pleurales y pericardio sin alteraciones. Corazón de tamaño normal. Grandes vasos mediastínicos de trayecto y calibre normales. Placas de ateroma parcialmente calcificadas parietales aórticas y en tronco arterial braquiocefálico. No se observa linfonodos mediastínicos aumentados de tamaño. Secuelas de fracturas costales posteriores izquierdas. Acentuados cambios degenerativos en columna dorsal. Tiroides heterogénea, aumentada de tamaño, con nódulo en lóbulo tiroideo derecho de 6 mm. El tronco celíaco en un vaso muy pequeño, filiforme, menor de 2 mm y aparentemente sus ramas reciben flujo desde la arteria mesentérica superior.

Impresión:
Bocio y nódulo tiroideo derecho. Ateromatosis aórtica y de troncos supraaórticos. Tronco celíaco hipoplásico.